TC DE TÓRAX

DESCRIPCIÓN DE HALLAZGOS:
Aorta torácica de calibre y trayecto conservados en todos sus segmentos. Medidas de la aorta: - Anillo valvular aórtico: 22 mm. - Porción sinusal: 32 mm. - Unión sino-tubular: 24 mm. - Aorta ascendente: 27 mm. - Arco aórtico transverso: 28 mm. - Istmo: 22 mm. - Aorta descendente:24 mm. - Aorta infradiafragmática: 22 mm. - Aorta a la altura del tronco celíaco: 21 mm. - Aorta a la altura de la arteria mesentérica superior: 19 mm. Tronco de la arteria pulmonar de 23 mm de diámetro de calibre normal. Corazón de tamaño normal. No se observa derrame pericárdico. No se observan linfonodos mediastínicos aumentados de tamaño. Algunos linfonodos axilares izquierdos prominentes, que miden hasta 11 mm en su diámetro axial máximo, conservando su morfología habitual, inespecíficos. No se identifica derrame pleural ni neumotórax. Árbol traqueo-bronquial principal permeable. Pulmones adecuadamente insuflados, sin imágenes de condensación ni nódulos sospechosos. Nódulo calcificado en lóbulo superior derecho, benigno. Esqueleto torácico sin lesiones óseas traumáticas ni infiltrativas evidentes. Pequeña hernia hiatal por deslizamiento.

IMPRESIÓN:
Pequeña hernia hiatal por deslizamiento.